Tomografía computada de tórax
Hallazgos: Vía aérea principal permeable. Leve engrosamiento bronquial. Bandas atelectásicas en lóbulos inferiores y segmento posterior del lóbulo superior derecho. Pequeñas densidades centrolobulillares en el lóbulo superior derecho y, en menor medida, en el lóbulo superior izquierdo. No se observa focos de de aspecto sospechoso. No se observa derrame pleural. Grandes vasos mediastínicos permeables y de calibre conservado. No se observa adenopatías. Hernia hiatal por deslizamiento con parte del fondo gástrico ascendido al tórax. No se observan lesiones óseas destructivas.
Impresión diagnóstica: Tenues densidades centrolobulillares en lóbulos superiores, de aspecto inflamatorio. Hernia hiatal.